Tomografía computada de tórax

Hallazgos:
Se demuestra signos de una levo-transposición de los grandes vasos, caracterizada por discordancias aurículo ventricular y ventrículo arterial, el ventrículo sistémico se ubica a la izquierda y presenta trabeculado y banda moderadora característicos de VD, con moderada hipertofia y estenosis relativa del tracto de salida. Se logra adecuado contraste a nivel de arteria pulmonar y ramas segmentarias, la que nace posterior a la aorta desde el tracto de salida del ventrículo ubicado a la derecha (morfológicamente izquierdo), este vaso mide 42mm. a nivel de su bifurcación. No se observan defectos de llene sugerentes de trombos. Árbol tráqueo-bronquial principal permeable. Bronquio traqueal derecho. Grandes vasos mediastínicos de calibre normal. Aorta ascendente mide 30mm, y su porción descendente mide 23mm. raiz aortica de morfología tricúspide, seno no coronariano dirigido a anterior. Vena cava izquierda persistente que desemboca en aurícula derecha. Pulmones moderadamente insuflados, sin nódulos. Pequeños focos atelectásicos basales posteriores. No se observan linfonodos mediastínicos aumentados de tamaño.

Impresión diagnóstica:
Examen negativo para tromboembolismo pulmonar. Transposición corregida de grandes vasos. Vena cava izquierda persistente, con drenaje anómalo a la aurícula izquierda.